Informe de TC de tórax

Hallazgos:
Arbol tráqueo bronquial principal permeable. En ambos lóbulos inferiores se observa septos engrosados lisos, atelectasia pasiva en segmentos basal posterior del lóbulo inferior izquierdo. Derrame pleural bilateral de leve cuantía, sin bien mayor a izquierda. No observo áreas de condensación ni panalización de parénquima pulmonar. Escasos imágenes de enfisema centro acinar en lóbulo superior derecho. Adenopatías pre-aórticas de hasta 10 mm. de diámetro, corazón aumentado de tamaño en forma difusa. Destaca hipertrofia del ventrículo izquierdo, especialmente la pared septal que alcanza 22 mm. Gruesa calcificación de la fibrosa mitroaórtica. No observo derrame pericárdico. Esófago torácico de características tomográficas normales. Las arterias coronarias presentan calcificaciones finas en arteria descendente anterior y circunfleja. Los cortes que incluyen abdomen muestran atrofia renal bilateral, cálculos renales bilaterales y múltiples cálculos vesiculares.

Impresión diagnóstica:
Septos engrosados en lóbulos inferiores, que podría estar en el contexto de edema intersticial. Derrame pleural leve bibasal asociado a condensación atelectásica del lóbulo inferior izquierdo. Cardiomegalia asociada a hipertrofia asimétrica del miocardio ventricular izquierdo. Gruesa calcificación de la fibrosa mitroaórtica. Ateromatosis aorto coronaria. Signos de daño renal crónico bilateral asociado a litiasis renal bilateral. Colelitiasis.